Tomografía computada de tórax
Hallazgos: Árbol traqueo-bronquial principal permeable, con engrosamiento de paredes bronquiales. Pulmones sin focos de condensación ni nódulos sospechosos. Discreto mayor aumento de tamaño de las áreas de panalización subpleural manteniendo predominio en lóbulos superiores, sin gradiente ápico-basal. Ha aumentado levemente las zonas de retículo intralobulillar asociado a bronquiectasias y bronquielectasias por tracción. Aumento del componente en vidrio esmerilado de predominio bibasal. Superficies pleurales y pericardio sin alteraciones. Corazón de tamaño normal. Tronco de la arteria pulmonar aumentado de diámetro, mide 33 mm. El resto de los grandes vasos mediastínicos de trayecto y calibre normales. Tenues placas ateromatosas calcificadas aórticas y coronarias. Han disminuido de tamaño las adenopatías paratraqueales superiores e inferiores, subaórticas, subcarinales e hiliares, las de mayor tamaño miden hasta 16 mm de diámetro menor. Esqueleto torácico sin lesiones infiltrativas ni traumáticas.
Impresión: Enfermedad pulmonar difusa fibrosante, con signos de progresión al comparar con estudio anterior. Leve disminución de tamaño de las adenopatías mediastínicas e hiliares. Resto del examen sin cambios.